Hallazgos:
Árbol traqueo-bronquial principal permeable. Pequeño traqueocele derecho. Leve dilatación bronquial difusa, algo mayor en el lóbulo medio. Pulmones adecuadamente insuflados, sin imágenes de condensación. Vidrio esmerilado difuso bilateral simétrico de predominio en los lóbulos inferiores, mayor en la regiones peribroncovasculares, sin bronquiolectasias por tracción ni panal. En los lóbulos inferiores de la periferia se observan pequeñas áreas de condensación. Superficies pleurales y pericardio sin alteraciones. No se observa derrame pleural. Corazón de tamaño normal. Grandes vasos mediastínicos de trayecto y calibre normales. No se observan linfonodos mediastínicos mayores de 10 mm. Esqueleto torácico sin lesiones.

Impresión diagnóstica:
Enfermedad pulmonar difusa con patrón inconsistente con UIP. Considerar compromiso pulmonar secundario a colagenopatía.